DESCRIPCIÓN DE HALLAZGOS:
Árbol tráqueo-bronquial principal permeable. Grandes vasos mediastínicos de trayecto y calibre normal. Condensaciones en lóbulo medio, lóbulo inferior derecho e inferior izquierdo de aspecto atelectásico. No se observa derrame pleural. Neumotórax leve derecho con tubo pleural localizado en receso posterior. No se observa linfonodos mediastínicos aumentados de tamaño. Corazón de tamaño normal. Enfisema subcutáneo derecho.

IMPRESIÓN:
Neumotórax derecho leve. Atelectasias bilaterales mayor a derecha. Enfisema subcutáneo derecho leve.